Hallazgos: Se obtiene contraste adecuado de la arteria pulmonar y sus ramas. Tronco de la arteria pulmonar de calibre normal (21 mm). No se observa defectos de llene sugerentes de trombo hasta ramas segmentarias del lecho arterial pulmonar. Árbol tráqueo-bronquial principal permeable. Aorta de trayecto y calibre normal. Pulmones bien insuflados, sin sombras de condensación ni nódulos. Finas bandas atelectásicas en las bases pulmonares. No se observa derrame pleural. No se observa linfonodos mediastínicos aumentados de tamaño. Corazón de tamaño normal.
Impresión diagnóstica: Examen sin evidencias de tromboembolia pulmonar.